Tomografía computada de tórax
Hallazgos: Árbol tráqueo-bronquial principal permeable. No se observan imágenes de condensación. No se observan Las opacidades opacidades y atelectasias descritas en examen previo. Persiste el nódulo sólido de 3 mm en segmento anterior del lóbulo inferior derecho sin cambios respecto a examen previo. No se observa derrame pleural. Grandes vasos mediastínicos de trayecto y calibre normal. No se observa linfonodos mediastínicos aumentados de tamaño. Corazón de tamaño normal.
Impresión diagnóstica: Regresión de opacidades parenquimatosas previamente descritas Persiste pequeño nódulo sólido basal derecho, sin cambios.